TOMOGRAFÍA COMPUTADA DE TÓRAX
DESCRIPCIÓN DE HALLAZGOS: Examen técnicamente adecuado, con buena opacificación de la arteria pulmonar y sus ramas. No se observan defectos de llene en el árbol arterial pulmonar compatibles con trombos. Tronco de la arteria pulmonar de 22 mm de diámetro. Cámaras cardiacas de tamaño conservado, con relación VD/VI < 1. Aorta de calibre normal, con calcificaciones parietales. No se observan adenopatías hiliares ni mediastínicas. No se observa derrame pleural ni pericárdico. Árbol traqueo-bronquial principal permeable. Pulmones adecuadamente insuflados, sin imágenes de condensación. Tres nódulos sólidos de hasta 7 mm en el lóbulo medio, dos de 4 mm en el lóbulo inferior derecho y tres 3 mm en el lóbulo superior izquierdo, Esqueleto torácico sin lesiones traumáticas recientes ni destructivas. Porción visible del hígado de contorno nodular, con prominencia del caudado y con lesiones focales mal definidas, de hasta 10 mm.
IMPRESIÓN DIAGNÓSTICA: Examen sin evidencias de tromboembolismo pulmonar. Nódulos pulmonares de naturaleza indeterminada. Ateromatosis aórtica. Signos de daño hepático crónico, con lesiones focales de naturaleza indeterminada.